Informe de TC de tórax
Hallazgos: Extensos conglomerados de adenopatías cervicales inferiores, supraclaviculares, en los compartimentos del mediastino, además del hilio pulmonar derecho, de aspecto neoplásico. Árbol traqueo-bronquial principal permeable. No se observan imágenes de condensación, neumotórax ni nódulos de carácter sospechoso. Condensación atelectásica del segmento lateral del lóbulo medio. Superficies pleurales y pericardio sin alteraciones. Corazón de tamaño normal. Grandes vasos mediastínicos de trayecto y calibre normales. Tiroides de aspecto normal. Esqueleto torácico sin lesiones traumáticas ni infiltrativas evidentes.
Impresión: Adenopatías hiliares derechas, cervicales y mediastínicas consistente con síndrome linfoproliferativo. Atelectasia parcial del lóbulo medio.